Informe de TC de tórax
Hallazgos: Examen técnicamente adecuado, con buena opacificación de la arteria pulmonar y sus ramas. No se observan defectos de llene en el árbol arterial pulmonar compatibles con trombos. Tronco de la arteria pulmonar de 22 mm de diámetro. Cámaras cardiacas de tamaño conservado, con relación VD/VI < 1. Grandes vasos mediastínicos sin alteraciones. Ateromatosis cálcica aorto-coronaria y de vasos supraaórticos. No se observan linfonodos mediastínicos aumentados de tamaño. Superficies pleurales y pericardio sin alteraciones. Árbol traqueo-bronquial principal permeable. Elevación del hemidiafragma derecho con atelectasia pasiva parcial del lóbulo medio y segmentos basales del lóbulo inferior derecho. Leve enfisema paraseptal en los segmentos superiores y basales posteriores y laterales de ambos lóbulos inferiores. Esqueleto torácico sin lesiones traumáticas ni infiltrativas evidentes.
Impresión: Examen sin evidencias de tromboembolismo pulmonar. Ateromatosis aorto-coronaria y de vasos supraaórticos. Elevación del hediafragma derecho con atelectasia pasiva del parénquima adyacente. Leve enfisema paraseptal en ambos lóbulos inferiores.